TC DE TÓRAX

HALLAZGOS:
Árbol tráqueo-bronquial principal permeable. Pulmones sin imágenes de condensación ni nódulos mayores de 4 mm. Pequeño nódulo subpleural en el segmento lateral del lóbulo medio de 3 mm, que impresiona corresponder a impactación mucosa. Superficies pleurales y pericardio sin alteraciones. Corazón de tamaño normal. Grandes vasos mediastínicos de trayecto y calibre normal. No se observa linfonodos mediastínicos aumentados. Linfonodo axilar izquierdo de 12 mm, inespecífico. Área hipodensa retroareolar izquierda de aproximadamente 34 mm, asociada a engrosamiento del plano cutáneo, posiblemente en contexto de diagnóstico de referencia. Esqueleto torácico sin lesiones traumáticas ni destructivas. Lesión hipodensa de 20 mm en el segmento hepático IVA, de aspecto quístico.

IMPRESIÓN:
Examen sin evidencias de diseminación torácica.